Informe de TC de tórax

Descripción de hallazgos:
Árbol tráqueo-bronquial principal permeable. Enngrosamiento del intersticio axial y periférico en forma bilateral, mayor a izquierda, que impresiona de leve menor cuantia que en estudio previo. Han regresado los focos de condensación en el segmento anterior del lóbulo superior izquierdo y en segmentos basales del lóbulo inferior del mismo lado, con remisión parcial del descrito en segmento lingular. Opacidades reticulares y bronquiolectasias en el vértice lóbulo superior derecho, sin variaciones significativas. Grandes vasos mediastínicos de calibre conservado. Calcificaciones parietales en aorta y troncos supraaorticos. Ha disminuido levemente e engrosamiento pleural izquierdo. No se observa derrame pleural. Cambios post-pleurodesis. Linfonodos paracardiacos, axilares bilaterales y mamarios bilaterales sin cambios. Corazón de tamaño normal. Leve cantidad de líquido pericárdico asociado a aumento de la densidad del tejido adiposo del mediastino, sin mayores cambios respecto estudio previo. Nódulo sólido quístico tiroideo izquierdo de 22 mm. Nódulo sólido mamario derecho de 10 mm. Nódulos cutáneos de similares características que en examen anterior. Lesión ósea sin cambios.

Impresión:
Signos de linfangitis carcinomatosa bilateral, que impresionan haber disminuido levemente respecto estudio anterior, al igual que el engrosamiento pleural izquierdo. Focos de condensaciones izquierdas en remisión. Adenopatías axilares, paracardiacas y mamarias internas, sin cambios.. Signos sugerentes de infiltración neoplásica pericárdica y mediastínica, sin cambios. Nódulo mamario derecho, cutáneos y tiroideo izquierdo, sin cambios.